Descripción de hallazgos: Vía aérea principal permeable. No se observa focos de condensación. Pequeños nódulos de 2 mm adyacente a la cisura menor y de 3 mm en el segmento superior de la língula (imagen 134), sin cambios. Nódulo de 5 mm en el segmento basal lateral del lóbulo inferior derecho, con pequeña calcificación periférica, también sin cambios (imagen 220). No se observa derrame pleural. Grandes vasos mediastínicos permeables y de calibre conservado. Corazón de tamaño normal. No se observa derrame pericárdico. No se identifica adenopatías mediastínicas ni hiliares. Tenues imágenes hipodensas en el esqueleto axial, algunas borran discretamente la cortical interna de los huesos comprometidos, presentes en examen previo, sin variaciones.
Impresión: Pequeños nódulos pulmonares bilaterales estables en número y tamaño. Tenues imágenes hipodensas en el esqueleto axial, inespecíficas.